Informe de TC de tórax
Descripción de hallazgos: Árbol tráqueo-bronquial principal permeable. Imágenes en vidrio esmerilado difuso en ambos campos pulmonares, con respeto de los lóbulos inferiores, asociado a engrosamiento septal predominantemente apical. Existe cierto respeto subpleural hacia los lóbulos superiores. Corazón de tamaño conservado. Grandes vasos mediastínicos de trayecto y calibre normal. El tronco de la arteria pulmonar mide 28 mm la Aorta ascendente mide 32 mm. No se observa derrame pleural. No se observa linfonodos mediastínicos aumentados de tamaño. No se observan lesiones óseas destructivas
Impresión: Imágenes en vidrio esmerilado asociado a engrosamiento septal según lo descrito, inespecíficas, que plantean dentro de los diagnósticos diferenciales SDRA, Infección, Hemorragia alveolar entre otros, correlacionar con antecedentes clínicos.